Tomografía computada de tórax
Hallazgos: Examen técnicamente adecuado, con buena opacificación de la arteria pulmonar y sus ramas. Defecto de llene para rama del segmento basal posterior del lóbulo inferior derecho, compatible con trombo. Tronco de la arteria pulmonar de 29 mm de diámetro. Cámaras cardiacas de tamaño conservado, con relación VD/VI < 1. Grandes vasos mediastínicos de trayecto y calibre normales. Placas de ateroma mixtas en el arco y aorta descendente. No se observan linfonodos mediastínicos aumentados de tamaño. Superficies pleurales y pericardio sin alteraciones. Árbol traqueo-bronquial principal permeable. Pulmones sin imágenes de condensación ni nódulos sospechosos. Áreas de atrapamiento aéreo que determinan patrón en mosaico en ambos campos pulmonares, asociado a leve engrosamiento de las paredes bronquiales. Esqueleto torácico sin lesiones traumáticas.
Impresión: Tromboembolismo pulmonar agudo de ramas segmentarias del LID, sin sobrecarga ventricular. Patrón en mosaico en ambos campos pulmonares, que puede estar en contexto de enfermedad de vía aérea pequeña. Ateromatosis mixta del arco aórtico y aorta descendente.